Descripción de hallazgos: Pequeño defecto de llene en bifurcación de arteria para el segmento lateral del lóbulo medio, compatible con trombo. El tronco de la arteria pulmonar principal mide 21 mm. Corazón de tamaño normal. La relación ventrículo derecho - ventrículo izquierdo es menor de 1. Ateroesclerosis aórtica y de arterias coronarias. Pequeño linfonodo paracardíaco aumentado de tamaño (10 mm). Tráquea y bronquios permeables, de calibre normal. Disminución de volumen en el lóbulo inferior izquierdo. No se observa nódulos pulmonares. Superficies pleurales normales. Lesiones focales hepáticas con aspecto de implantes secundarios.
Impresión: Signos de tromboembolismo pulmonar segmentario en el lóbulo medio, sin signos de sobrecarga ventricular derecha. Linfonodo paracardíaco levemente aumentado de tamaño. Metástasis hepáticas.